Informe de TC de tórax
Descripción de hallazgos: Vía aérea central permeable, de calibre normal. Pulmones adecuadamente insuflados, presentando leve enfisema. Banda de fibrosis paravertebral en lóbulo inferior derecho, sin cambios. No observo nódulos pulmonares sospechosos. Corazón y grandes vasos mediastínicos de calibre y trayecto normal, no se demostró adenopatías mediastínicas. Reservorio subcutáneo en pared torácica superior derecha con extremo distal del catéter insinuado en la aurícula derecha. No hay alteraciones de la pleura, ni el pericardio. En el esqueleto torácico no se demostró lesiones de tipo destructivas.
Impresión diagnóstica: Sin evidencia de diseminación torácica de primario conocido.